Tomografía computada de tórax
Hallazgos: Árbol traqueo-bronquial principal permeable, con secreciones traqueales. Leve engrosamiento de paredes de bronquios segmentarios, predominantemente de los lóbulos inferiores. En el segmento medial del lóbulo medio hay extensas opacidades centrolobulillares, compatible con bronquiolitis. Atelectasia parcial lobar inferior izquierda con leve derrame pleural ipsilateral, en el espesor de atelectasia se reconoce áreas nodulares hipodensas y tumefacta, que pueden presentar focos neumónicos o nódulos subyacente. Algunas bandas atelectásicas basales derechas y derrame laminar. Bandas cicatriciales apicales izquierdas. En el segmento lateral el lóbulo medio se observa un nódulo sólido de 3 mm, (imagen 198), y en el segmento apicoposterior de lóbulo superior izquierdo, otro nódulo de 3 mm. (Imagen 118). Corazón de tamaño normal. No se observa derrame pericárdico. El tronco de la arteria pulmonar se encuentra aumentado de calibre, mide hasta 32 mm de diámetro. Resto de grandes vasos mediastínicos de calibre y trayecto conservado. Ateromatosis calcificada del arco aórtico. No se observa linfonodos mediastínicos aumentados de tamaño. Esqueleto torácico sin lesiones traumática sin infiltrativas evidentes.
Impresión diagnóstica: Atelectasia pasiva lobar inferior izquierda, con zonas tumefacta se en su interior que pueden presentar focos neumónicos, en nódulo pulmonar subyacente, se sugiere controlar. Nódulos pulmonares sólidos, de naturaleza indeterminada. Escasos focos de bronquiolitis. Derrame pleural bilateral leve, mayor a izquierda. Signos de hipertensión pulmonar. Ateromatosis calcificada aórtica.